Descripción de hallazgos:
Examen con buena opacificación de la arteria pulmonar y sus ramas. No se observan defectos de llene en el árbol arterial pulmonar compatibles con trombos. Tronco de la arteria pulmonar de 21 mm de diámetro. Cámaras cardiacas de tamaño conservado, con relación VD/VI < 1. No se observa derrame pericárdico. Adenopatía sub aórtica de 10 mm e hiliar derecha de 12 mm. Tiroides aumentada tamaño. Derrame pleural laminar bilateral. Árbol traqueo-bronquial principal permeable. Múltiples opacidades en vidrio esmerilado, asociado a pequeños focos de condensación que comprometen todos los lóbulos pulmonares, de distribución predominantemente peribroncovascular. El compromiso del parénquima pulmonar es de aproximadamente un 40%. Esqueleto torácico sin lesiones de aspecto agresivo.

Impresión diagnóstica:
Examen sin evidencias de tromboembolismo pulmonar. Neumonía multifocal, altamente sugerente de neumonia COVID 19. Derrame pleural laminar bilateral. Adenopatía mediastínica e hiliar derecha. Tiroides aumentada tamaño.